Antecedentes:
Derrame pleural.

Hallazgos:
Tráquea y bronquios principales permeables. No se identifican imágenes de condensación ni nódulos sospechosos. Severo derrame pleural derecho, con densidad líquida y sin signos sugerentes de loculación. Determina atelectasia lobar inferior derecha, del lóbulo medio y del segmento posterior del lóbulo superior derecho. Campo pulmonar izquierdo sin alteraciones significativas. Bandas atelectásicas basales izquierdas. Leve cantidad líquido pericárdico. Grandes vasos mediastínicos de calibre normal. Calcificaciones parietales aórticas y en origen de los troncos vasculares supraaórticos. Tronco de la arteria pulmonar mide 29 mm. Corazón de tamaño normal. Algunos linfonodos mediastínicos y cervicales bajos de hasta 10 mm, inespecíficos. Esqueleto torácico sin lesiones agresivas evidentes. Fracturas antiguas con hundimiento de la plataforma superior de cuerpos vertebrales dorsales bajos y lumbar alto.

Impresión diagnóstica:
Severo derrame pleural derecho. Leve derrame pericárdico. Ateromatosis aórtica y de troncos supraaórticos.